TC de tórax

Descripción de hallazgos:
Árbol traqueo bronquial principal permeable. En el parénquima pulmonar persiste un compromiso difuso, caracterizado por micro nódulos de distribución peri linfáticas presentes en ambos lóbulos superiores y opacidades reticulares de distribución periférica, no se observa áreas de panalización y este compromiso difuso no ha variado con respecto a estudio previo. Ya no es visible el pequeño nódulo de forma triangular no calcificado en el segmento superior de la língula. El linfonodo descrito en el hilio pulmonar izquierdo ha disminuido levemente de tamaño alcanzando actualmente 10 mm. Persiste una dilatación leve de la aorta ascendente, que alcanza 4.3 cm, sin variación. Corazón de tamaño normal. No se observa derrame pericardico ni pleural.

Impresión:
Desaparición del nódulo pulmonar descrito previamente. Enfermedad pulmonar intersticial estable. Leve dilatación de la aorta ascendente, estable.